TOMOGRAFÍA COMPUTADA DE TÓRAX
HALLAZGOS: Árbol traqueo-bronquial principal permeable. Pulmones sin imágenes de condensación. Nódulo pulmonar sólido ubicado en el segmento basal lateral del lóbulo inferior derecho, mide 6 mm (imagen 160), sin cambios respecto a estudio previo. Atelectasia cicatricial que compromete los segmentos apical y posterior del lóbulo superior derecho y superior del lóbulo inferior derecho, con bronquiectasias quísticas y cilíndricas y nódulos calcificados. Algunos otros cambios cicatriciales en el lóbulo medio y en la língula. No se observa derrame pleural. Pericardio sin alteraciones. Calcificación lineal pleural basal derecha. Corazón de tamaño normal. Grandes vasos mediastínicos de trayecto y calibre normales. Ateromatosis cálcica aórtica. Prominencia de arterias bronquiales que se dirigen hacia el lóbulo superior derecho. No se observa linfonodos mediastínicos aumentados de tamaño. No se observa lesiones óseas infiltrativas. Tiroides presenta aumento de tamaño, con nódulos hipodensos bilaterales.
IMPRESIÓN: Examen sin evidencias de diseminación intratorácica de primario conocido. Ateromatosis aórtica. Cambios secuelares pulmonares derechos, posiblemente por TBC. Bocio nodular.